HALLAZGOS: En el territorio vascular pulmonar se observan defectos de llene en arterias para el lóbulo medio y el lóbulo inferior derecho compatibles con tromboembolismo. El tronco de la arteria pulmonar mide 1.9 cm. La relación ventrículo derecho-ventrículo izquierdo es menor de 1. Condensación en el lóbulo medio y en el lóbulo inferior derecho, que se relacionan con las imágenes de trombos visibles en arterias para estos lóbulos. Aorta de calibre normal. Corazón de tamaño normal. No se observan linfonodos mediastínicos o hiliares aumentados de tamaño. Tráquea y bronquios permeables. Leve derrame pleural derecho. Escasas bandas atelectásica basales izquierdas. Aumento de tamaño del lóbulo tiroideo derecho con imagen nodular profunda de 1.4 cm.
IMPRESIÓN DIAGNÓSTICA: Signos tomográficos de tromboembolismo pulmonar. Focos de condensación en el lóbulo medio y lóbulo inferior derecho, compatibles con hemorragia y/o infarto pulmonar. Leve derrame pleural derecho. Posible nódulo tiroideo derecho.